Antecedentes clínicos: Aorta torácica de calibre normal. Algunas placas de ateroma no calcificadas en aorta descendente y otro parcialmente calcificada en la aórtico. No identifico disección, hematomas murales ni aneurismas. Principales ramas supraaórticas permeables. La arteria pulmonar y sus ramas con insuficiente opacificación, no muestran defectos de llene compatibles con trombos. Tronco de la arteria pulmonar de 23 mm. Vena cava superior, yugulares internas y subclavias permeables. Corazón de tamaño normal, sin derrame pericárdico. No identifico adenopatías mediastínicas. Vía aérea central permeable con escasas secreciones en tráquea. No identifico focos de condensación ni nódulos sospechosos. Banda atelectásica subsegmentaria en língula. No se observa derrame pleural ni neumotórax. No se identifican lesiones óseas de aspecto agresivo en el esqueleto torácico.
Impresión: Ateromatosis aórtica parcialmente calcificada. Resto del estudio sin hallazgos de significado patológico.